Informe de TC de tórax

Hallazgos:
Árbol traqueo bronquial principal permeable. En el parénquima pulmonar se demuestra enfisema pulmonar moderado, de distribución predominantemente centrolobulillar y en lóbulos superiores. Nódulo de forma alargada, de 4 mm en el segmento lateral del lóbulo medio. No observo otros nódulos pulmonares ni masas. La aorta torácica se ve elongada, tortuosa y con placas ateromatosas parietales. La arteria pulmonar de calibre normal. No hay adenopatías mediastínicas. Corazón de tamaño normal. Calcificaciones de arterias coronarias. No observo derrame pericárdico.

Impresión diagnóstica:
Moderado enfisema. Diminuto nódulo pulmonar de aspecto más bien benigno. Ateromatosis aorto-coronaria.